Descripción de hallazgos: Obs tumor de vesícula biliar infiltrante, estudio de etapificación. Hallazgos. Vía aérea principal permeable, con secreciones en el lumen de la tráquea. No se observa focos de condensación ni nódulos pulmonares. Bandas atelectásicas bibasales. Superficie pleural lisa, líquido pleural laminar derecha. Nódulos tiroideos bilaterales hipodensos. Grandes vasos mediastínicos permeables y de calibre conservado, con placas de ateroma calcificadas y no calcificadas en aorta y troncos supraaórticos. Corazón de tamaño normal. Calcificaciones coronarias, no se observa derrame pericárdico. Hernia hiatal por deslizamiento, con fondo y parte del cuerpo gástrico ascendidos al tórax. No se identifican adenopatías. Tampoco lesiones óseas de carácter agresivo.
Impresión diagnóstica: Líquido pleural laminar derecho. Ateromatosis aortocoronaria. Hernia hiatal. Nódulos tiroideos.